Informe de TC de tórax

Hallazgos:
Árbol traqueo-bronquial principal permeable. Engrosamiento bronquial. Leve enfisema bilateral centrolobulillar sin cambios. La atelectasia parcial del lóbulo medio promedia sin cambios significativos. Han aparecido imágenes de atelectasia del segmento medial del lóbulo medio asocia un pequeño foco de condensación a este nivel. También se observan focos de condensación en el segmento anterior del lóbulo superior izquierdo y basal posterior izquierdo. No se observan nódulos pulmonares que sospechosos. Corazón de tamaño normal, calcificaciones en la válvula aórtica. Pericardio fino. Grande vasos mediastínicos de trayecto y calibre normales. Aisladas placas de ateroma calcificadas en el arco aórtico. No se observan linfonodos mediastínicos aumentados de tamaño. Reservorio de quimioterapia en el plano subcutáneo sobre el musculo pectoral mayor, con catéter cuyo extremo distal se ubica en la vena innominada. Esqueleto torácico sin lesiones traumáticas ni infiltrativas.

Impresión:
Pequeños focos de condensación bilaterales, con mayor probabilidad de origen inflamatorio. Persiste atelectasia parcial del lóbulo medio, sin cambios significativos Resto del estudio sin variaciones.